Informe de TC de tórax
Descripción de hallazgos: Árbol traqueo-bronquial principal permeable. Imagen de condensación - atelectasia lobar inferior y parcial del lóbulo superior del pulmón izquierdo. Se asocia la presencia de derrame pleural de moderada cuantía. Leve derrame pleural derecho, con atelectasias subsegmentarias basales ipsilaterales. Engrosamiento de las cisuras y liso de los septos, esto último algo mayor en el campo pulmonar derecho y hacia la bases. Leve derrame pericárdico. Corazón de tamaño conservado. Calcificaciones en el plano del anillo mitral. Grandes vasos mediastínicos de trayecto y calibre normales. Placas calcificadas en aorta y vasos supraaórticos. Adenopatía paratraqueal inferior derecha de 15 mm. Lesión esclerótica del cuerpo vertebral T11 ya conocida, de aspecto infiltrativo. También se identifican otras lesiones escleróticas, una metaepifisiaria proximal clavícular derecha y en el séptimo arco costal derecho. Masa con densidad de partes blandas retrocrural izquierda, sin cambios. Marcados cambios de aspecto edematoso de las partes blandas y del plano celular subcutáneo de la pared torácica.
Impresión: Imágenes de condensación.- atelectasia en el campo pulmonar izquierdo, asociado a moderado derrame pleural. Derrame pleural derecho y pericárdico leves. Engrosamiento septal y cisural de aspecto congestivo. Masa retrocural izquierda sin cambios. Adenopatìa paratraqueal izquierda. Ateromatosis aórtica y de vasos supraaórticos. Lesión esclerótica en cuerpo vertebral T11 de aspecto infiltrativo. Lesiones escleróticas en clavícula derecha y del séptimo arco costal derecho, posiblemente secundarias. Cambios edematosos de las de blandas de la pared torácica.